Informe de TC de tórax

Descripción de hallazgos:
Secreciones en tráquea. Bronquios principales permeables. No se identifican nódulos ni condensaciones. Corazón de tamaño normal. Pericardio sin alteraciones. Grandes vasos mediastínicos de calibre conservado, permeables. La arteria vertebral izquierda nace en el arco aórtico. El tronco de la arteria pulmonar mide 23 mm. Se observan algunas placas de ateroma calcificados en arterias coronarias. No se aprecia linfonodos mediastínicos aumentados de tamaño. No se identifica lesiones óseas destructivas.

Impresión:
Ateroesclerosis de arterias coronarias.